Descripción de hallazgos:
Tráquea y bronquios principales permeables. Atelectasias planas en ambos lóbulos inferiores. Nódulo triangular aplanado de 7 mm. en lóbulo medio. Nódulo calcificado de 3 mm. en lóbulo superior derecho. Leve aumento de densidad del tejido adiposo mediastínico en la región subtiroídea posiblemente postquirúrgico. No observo colecciones . No hay adenopatías mediastínicas. Aorta de arteria pulmonar de calibre y trayecto normal. Corazón de tamaño normal. No hay derrame pericárdico.

Impresión:
Nódulo aplanado a nivel del lóbulo medio, de aspecto benigno. Cambios postquirúrgico de mediastino superior en región subtiroídea. No se demostró adenopatías mediastínicas en este control. Atelectasias bibasales.